TC de tórax

Antecedentes clínicos:
Neutropenia febril, dolor abdominal en estudio. Se cuenta con tomografía de 2014 para comparar.

Descripción de hallazgos:
Vía aérea principal permeable. No se observa focos de condensación. Persisten opacidades reticulares pulmonares bilaterales, mayores en los lóbulos inferiores y de predominio periférico, asociadas a escasas bronquiolectasias por tracción, sin panalización y con un fino de respeto subpleural, que no han variado significativamente en extensión respecto a examen previo. No se observa nódulos pulmonares sospechosos. No se identifica derrame pleural. Grandes vasos del mediastino permeables y de calibre conservado. Placas ateromatosas calcificadas aórticas. Corazón de tamaño normal, sin derrame pericárdico. No se observa adenopatías mediastínicas, hiliares ni axilares. Pequeña hernia hiatal por deslizamiento. Catéter central derecho con extremo distal en vena cava superior. Esqueleto torácico sin lesiones infiltrativas.

Impresión:
Enfermedad pulmonar intersticial con elementos de fibrosis, estable. Ateromatosis aórtica leve. Pequeña hernia hiatal.